TC de tórax

Hallazgos:
Árbol traqueobronquial principal permeable. Leve engrosamiento bronquial difuso. Pulmones adecuadamente insuflados. No se identifican focos de condensación. Bandas atelectásicas subsegmentarias del lóbulo superior derecho y segmentos basales del lóbulo inferior izquierdo. Banda de aspecto cicatricial periférica en el segmento anterior del lóbulo superior derecho. Nódulos pulmonares sólidos (al menos 7), de hasta 5 mm, de bordes bien definidos. Superficies pleurales y pericardio sin alteraciones. Corazón de tamaño normal. Grandes vasos mediastínicos de trayecto y calibre conservado. Reservorio de quimioterapia en región pectoral derecha con extremo distal en vena cava superior. Ganglios retrocrurales aumentados de tamaño, de hasta 11 mm. No se identifican otros linfonodos mediastínicos aumentado de tamaño. Esqueleto torácico sin lesiones óseas de aspecto agresivo.

Impresión:
Pequeños nódulos pulmonares de naturaleza indeterminada. Adenopatías retrocrurales.